TC de tórax

Descripción de hallazgos:
Aorta ascendente y cayado de calibre normal, permeables. Dilatación fusiforme de la aorta descendente desde la altura del nacimiento de la subclavia izquierda, mide hasta 44 mm de diámetro, presenta un trombo parcial excéntrico que determina un lumen efectivo de 30 mm. Se extiende hasta el origen del tronco celiaco, con una longitud aproximada de 240 mm. Llama la atención que el trombo se ubica por fuera de algunas de las calcificaciones de la aorta y que plantea la posibilidad de su ubicación intramural en la capa media. No hay evidencia de rotura aórtica. Vasos supra-aorticos de trayecto y calibre normal, permeables. Circulación pulmonar de configuración normal, sin defectos de llene. Tronco de la arteria pulmonar de calibre normal, mide 22 mm de diámetro. No se observa flap de disección, pseudoaneurismas ni signos de sangrado activo. Cámaras cardiacas de tamaño normal. Calcificaciones coronarias. Stent en la ADA, permeable. No se observa adenopatías mediastínicas ni hiliares. No se observa derrame pleural. Leve enfisema paraseptal en lobulos superiores. Opacidades focales en vidrio esmerilado en LSI (im 75), y LII (im 142, 151), de hasta 14 mm. Esqueleto torácico sin lesiones traumáticas ni infiltrativas evidentes. Nódulo tiroideo izquierdo.

Impresión diagnóstica:
Dilatación de la aorta descendente. Hallazgos que pueden sugerir un hematoma intramural sin signos de complicación actual. Se recomienda controlar. Leve enfisema pulmonar. Opacidades en vidrio esmerilado en LSI y LII, de origen indeterminado. Pudieran ser de origen inflamatorio. Ateromatosis aorto-coronaria.